TC de tórax

Descripción de hallazgos:
Vía aérea central permeable. No se observan imágenes de consolidación ni nódulos en el parénquima pulmonar. Bandas cicatriciales bibasales sin cambios. No se observa derrame pleural ni neumotorax. Grandes vasos mediastínicos de trayecto y calibre conservados. Corazón de tamaño normal. Superficies pleurales y pericárdicas sin alteraciones. Han disminuido significativamente de tamaño las adenopatías previamente descritas cervicales inferiores bilaterales y mediastínicas bilaterales prevasculares, paratraqueales, subcarinales, paraesofágicas y retrocrurales; a modo de ejemplo, el conglomerado subcarinal que previamente medía 26 mm en su eje menor, actualmente mide 12 mm en el mismo eje. Reservio en pared torácica anterior derecha con catéter con exctremo en vena cava superior.

Impresión:
Significativa disminución de tamaño de las adenopatías descritas previamente.